Hallazgos:
Aorta torácica permeable y de calibre normal en todos sus segmentos torácicos visibles. Leve ateromatosis calcificada en arco y porción descendente. No se observan flap de disección, hematoma intramural, ni engrosamientos parietales. Grandes vasos mediastínicos de trayecto y calibre conservados. Tronco de la arteria pulmonar mide 24 mm. Corazón de tamaño normal. Calcificaciones en vasos coronarios. Pericardio sin alteraciones. No se observa derrame pleural. No se identifican linfonodos mediastínicos aumentados de tamaño. Árbol tráqueo-bronquial principal permeable. No se observa focos de condensación. Finas opacidades atelectásicas en segmentos basales posteriores, posiblemente por decúbito. No se observan nódulos pulmonares sospechosos. Nódulo triangular paracisural derecho de 6 mm ((imagen 168), que impresiona corresponder a un linfonodo intrapulmonar. Esqueleto torácico sin lesiones infiltrativas ni destructivas evidentes.

Impresión diagnóstica:
Ateromatosis aorto - coronaria.